Tomografía computada de tórax
Descripción de hallazgos: Traquea y bronquios permeables, de calibre conservado. Signos de enfermedad pulmonar intersticial caracterizado por opacidades lineales e interfases irregulares de predominio cortical periférico y algunas áreas de compromiso peribroncovascular. Bronquiectasias y bronquiolectasias por tracción de distribución parcheada. Mínima panalización. Las alteraciones descritas de predominio en la regiones medias. Aumento atenuación en vidrio esmerilado en las mismas zona de reticulado. No se observan focos de condensación ni nódulos. Tenue patrón de atenuación en mosaico. No se observa derrame pleural. Grandes vasos del mediastino de trayecto y calibre conservado. Placas de calcio en la pared aórtica. Corazón de tamaño normal. Linfonodos mediastínicos levemente aumentados de tamaño de hasta 12 mm. No se identifican lesiones óseas.
Impresión diagnóstica: Signos enfermedad pulmonar intersticial fibrosa. Sus características no son típicas de una neumonía intersticial usual. Se sugiere considerar causas secundarias como una neumonitis por hipersensibilidad crónica.